Informe de TC de tórax
Hallazgos: Árbol traqueo-bronquial principal permeable. No se observa imágenes de condensación. Dos nódulos menores a 4 mm en el segmento apical del lóbulo superior derecho, sin cambios. (Imagen 101 e Imagen 116). Otro nódulo en vidrio esmerilado de 4 mm en el mismo segmento (imagen 98), sin cambios. Ha desaparecido opacidad nodular del segmento apical del lóbulo superior derecha de 6 mm, mencionado en estudio previo. Otros nódulos menores a 4 mm en el lóbulo superior izquierdo, sin cambios de tamaño. No han aparecido nuevos nódulos. Leve enfisema centrolobulillar. Superficie pleural y pericardio sin alteraciones. Corazón aumentado de tamaño a expensas de aurícula derecha. Grandes vasos mediastínicos de calibre y trayecto normales. Ateromatosis cálcica de aorta, coronarias y ramas supra aórticas. Adenopatías paratraqueal derecha e hiliar derecha de 11 y 12 mm que estudio previo corresponder a linfonodos de menos de 10 mm. Fractura del arco posterior de la quinta costilla derecha de aspecto secuelar. No se observan otras lesiones traumáticas ni destructivas. Hernia hiatal por deslizamiento, asociado a contenido líquido dentro del esófago. Tiroides aumentada de tamaño, a expensas de lóbulo derecho, asociado a dos imágenes quísticas hipodensas, estables.
Impresión diagnóstica: Adenopatías mediastínica e hiliar derecha, no evidentes en estudio previo. Nódulos pulmonares bilaterales menores de 4 mm, estables. Ateromatosis cálcica aortocoronaria. Cardiomegalia. Bocio tiroideo.